TOMOGRAFÍA COMPUTADA DE TÓRAX
HALLAZGOS: Nódulos pulmonares, extenso enfisema, tabaquismo suspendido en 2010. Se cuenta con examen de marzo de 2019 para comparar. Hallazgos. Examen muy limitado por artefacto de movimiento respiratorio, que disminuye calidad imagen. Vía aérea principal permeable. No se observa focos de condensación. Enfisema paraseptal leve y centrolobulillar confluente bilateral. Nódulo de 4 mm en el segmento anterior del lóbulo superior derecho, sin cambios (imagen 109). No es visible en este control el nódulo del segmento posterior del mismo lóbulo. No han aparecido otros nódulos. No se observa derrame pleural. Extensas calcificaciones parietales aórticas y en el origen de los troncos supraaórticos. Sin cambios la dilatación sacular del arco aórtico. Corazón de tamaño conservado. Extensas calcificaciones en arterias coronarias. No se observa derrame pericárdico. Linfonodos mediastínicos paratraqueales superiores derechos e inferiores bilaterales y paraaórticos, subaórticos y subcarinales aumentados de tamaño hasta 16 mm, sin cambios significativos. Acuñamiento del cuerpo vertebral de T6, ha aparecido leve disminución de altura de T5, con esclerosis de la plataforma inferior. Secuelas de fracturas costales bilaterales anteriores.
IMPRESIÓN: Pequeño nódulo del lóbulo superior derecho sin cambios y resolución del nódulo de mayor tamaño. Resto del estudio sin nuevos hallazgos ni variaciones significativas que consignar.